Descripción de hallazgos:
Árbol traqueo-bronquial principal permeable. Pequeñas bandas atelectásicas subsegmentarias en lóbulo inferior derecho. Escasas opacidades reticulares en los márgenes posteriores del LID. No se identifican nódulos pulmonares. Pericardio sin alteraciones. Corazón de tamaño normal. Grandes vasos mediastínicos de trayecto y calibre normales. No se observan linfonodos mediastínicos aumentados de tamaño. Esqueleto torácico sin lesiones de aspecto agresivo.

Impresión:
Examen sin signos de diseminación torácica. Opacidades reticulares en LID, inespecíficas, que pudieran traducir un grado mínimo de fibrosis.